TC de tórax

Hallazgos:
Traquea y bronquios permeables. Leves cambios cicatriciales en el segmento posterior del lóbulo superior derecho, asociado a dilatación bronquial. No se observan focos de condensación. Quiste enfisematoso en el lóbulo superior izquierdo. Nódulo de 4 mm en el segmento basal lateral del lóbulo inferior izquierdo. Nódulo de 3 mm en la língula. No se observa derrame pleural. Grandes vasos del mediastino de trayecto normal. Placas de calcio en la pared aórtica y troncos supraaórticos. Aumento de calibre del tronco de la arteria pulmonar, mide 33 mm. Corazón de tamaño normal. Pericardio sin alteraciones. Linfonodos hiliares y mediastínicos de tamaño normal. No se observan adenopatías supraclaviculares o axilares. No se observa lesiones óseas destructivas.

Impresión:
Leves cambios cicatriciales en el lóbulo superior derecho, asociado a algunas bronquiectasias a este nivel. Aumento de calibre del tronco de la arteria pulmonar. Arteriosclerosis aórtica y coronaria.